TOMOGRAFÍA COMPUTADA DE TÓRAX
HALLAZGOS: Examen con buena opacificación de la arteria pulmonar y sus ramas. Defecto de llene central para el segmento basal lateral y posterior derecho, compatibles con trombos agudos. El tronco de la arteria pulmonar es de calibre normal, mide 28 mm de diámetro. Corazón de tamaño normal, con adecuada relación entre el ventrículo derecho y el ventrículo izquierdo. Restantes grandes vasos mediastínicos de calibre y trayecto conservado. Ateromatosis calcificada de aorta y arterias coronarias. No se observa linfonodos mediastínicos aumentados de tamaño. Superficies pleurales y pericardio sin alteraciones. No se observa derrame. Árbol tráqueo-bronquial principal permeable. No se observa imágenes de condensación. Atelectasias subsegmentarias en língula y base izquierda. Nódulo pulmonar de 6 mm en segmento lateral del lóbulo medio (imagen 127). No se observa lesiones óseas destructivas.
IMPRESIÓN DIAGNÓSTICA: Tromboembolismo pulmonar agudo segmentario basal derecho, sin signos de sobrecarga de cámaras derechas. Nódulo pulmonar derecho, de naturaleza indeterminada. Ateromatosis aorto-coronaria. *Nota: Se indica a paciente que debe acudir médico tratante o a un servicio de urgencia a la brevedad.